Descripción de hallazgos: Adecuada opacificación de la arteria pulmonar y sus ramas, sin identificarse defectos de llenado. Tronco pulmonar mide 25 mm de diámetro mayor. Corazón de tamaño normal, con relación VD/VI conservada. Calcificaciones coronarias y en el plano valvular mitral. Pericardio fino. Clips quirúrgicos post revascularización miocárdica y electrodos epicárdicos. Aorta torácica de trayecto y calibre normal. Marcada ateromatosis cálcica con extensión a vasos supraaórticos. Tráquea y bronquios principales permeables. Resolución de las condensaciones bilaterales de todos los lóbulos pulmonares. Actualmente se observan como opacidades en vidrio esmerilado, con predominio en lóbulos superiores. Se ha resuelto la retracción y atelectasia. No han aparecido nuevos focos de condensación. Leve retículo y vidrio esmerilado posterior bilateral. Ligero derrame pleural derecho de leve mayor cuantía que en estudio previo, sin signos de tabicación o evidente engrosamiento pleural. Se ha resuelto el derrame pleural izquierdo. Pequeñas calcificaciones en relación a la pleura diafragmática, inespecíficas. Adenopatía paratraqueal izquierda de 11 mm, sin cambios. Esqueleto torácico sin lesiones traumáticas ni destructivas. Cambios degenerativos de la columna dorsal. Alambres de esternotomía continuos.
Impresión diagnóstica: Sin evidencia de tromboembolismo pulmonar. Opacidades en vidrio esmerilado bilaterales, residuales. Derrame pleural derecho de leve mayor cuantía. Resto del estudio sin cambios.